Hallazgos:
Aorta y arteria pulmonar de calibre normal. Corazón de tamaño normal. Leve derrame pericardico. No se observan adenopatías mediastínicas. Tráquea y bronquios principales permeables. Extenso derrame pleural bilateral asociado a condensaciones de segmentos basales de ambos lóbulos inferiores. No se observan signos de cavitación ni de loculación del derrame pleural.

Impresión:
Condensaciones bibasales asociadas a extenso derrame pleural bilateral. Las condensaciones pulmonares posiblemente corresponden a manifestación de atelectasia pasiva secundarias al derrame pleural. No se observa signos sugerentes de cavitacion. Derrame pericardico leve.